Tomografía computada de tórax
Descripción de hallazgos: Vía aérea principal permeable. No se identifica imágenes de condensación. Nódulo sólido de 3 mm parcialmente calcificado en su periferia del segmento apicoposterior del LSI (imagen 69), de aspecto benigno. No se observa derrame pleural ni pericárdico. Corazón de tamaño normal. Grandes vasos mediastínicos de calibre normal, permeables. El tronco de la arteria pulmonar mide 25 mm. No se observan linfonodos mediastínicos mayores 10 mm. Esqueleto torácico sin lesiones traumáticas ni destructivas.
Impresión: Examen sin hallazgos patológicos.